TOMOGRAFÍA COMPUTADA DE TÓRAX

DESCRIPCIÓN DE HALLAZGOS:
Leves imágenes de enfisema pulmonar. Pequeño nódulo de morfología triangular en el segmento apical del lóbulo superior derecho de 4 mm, de aspecto benigno. Superficies pleurales normales. Grandes vasos de configuración y calibre conservado. El tronco de la arteria pulmonar principal mide 23 mm. Corazón de tamaño normal. Leve engrosamiento pericárdico anterior. Linfonodos hiliares y mediastínicos normales.

IMPRESIÓN:
Enfisema pulmonar.